TC de tórax
Descripción de hallazgos: Árbol traqueobronquial permeable. Extenso foco de condensación excavado y necrótico con al menos tres cavitaciones en el segmento apicoposterior superior izquierdo, asociado a atelectasia segmentaria. Esta lesión apoya extensamente en la superficie de la pleura apical y mediastínica sin evidencia de invasión. Las estructuras vasculares se observan bien definidas, sin evidencia de amputación y los bronquios de calibre conservado. No se identifican lesiones masiformes. En el lóbulo inferior izquierdo se observa una condensación con broncograma aéreo en el segmento basal anteromedial. Focos de condensación y vidrio esmerilado peribronquiales en el lóbulo superior e inferior izquierdo de distribución parcheada. Pequeño nódulo calcificado en el segmento lateral del lóbulo medio. Grandes vasos mediastínicos de calibre conservado. Corazón de tamaño conservado. Superficies pleurales y pericárdica sin alteraciones. Adenopatías perihiliares y supraclaviculares izquierdas captantes de medio de contraste, de hasta 9 mm Espondilosis dorsal
Impresión diagnóstica: Condensación excavada y necrótica en lóbulo superior izquierdo asociado otros focos de menor tamaño en el pulmón izquierdo, de origen infeccioso. En el diagnóstico etiológico considerar una TBC versus lesión crónica sobreinfectada.